Tomografía computada de tórax
Hallazgos: Tráquea y bronquios: Leve engrosamiento de paredes bronquiales. Parénquima: Extensas áreas de fibrosis, caracterizadas por la presencia de bronquiectasias, bronquiolectasias por tracción y panal, de predominio subpleural, periférico mayor en las bases. Áreas parcheadas vidrio esmerilado en relación a los sitios de fibrosis antes mencionado. No se identifican focos de condensación ni nódulos mayores 5 mm. Pleura: Normal. Aorta torácica de calibre conservado. Ateromatosis coronaria. Leve dilatación de arteria bronquial izquierda. Arteria pulmonar aumentada de calibre, mide 35 mm. Corazón de tamaño normal. Pericardio sin alteraciones. Linfonodos mediastínicos e hiliares levemente aumentados de tamaño. Esqueleto torácico sin lesiones óseas de aspecto agresivo. Partes blandas de la pared: Sin hallazgos. Abdomen: Sin hallazgos.
Impresión: Enfermedad pulmonar difusa fibrosante, compatible con neumonía intersticial usual (UIP). Dilatación del tronco de la arteria pulmonar, que podría reflejar hipertensión pulmonar. Ateromatosis coronaria.